Tomografía computada de tórax

Hallazgos:
Arteria pulmonar y sus ramas derecha e izquierda permeables. No existen defectos de llene endoluminal sugerentes de trombos. El tronco de la arteria pulmonar mide 28 mm Corazón de tamaño conservado. Relación VD/VI menor a 1. Aorta de calibre y trayecto conservado. Aorta ascendente mide 33 mm y descendente 23 mm en su diámetro mayor. Tráquea y bronquios principales permeables. Se observa gran condensación del segmento lateral del lóbulo medio derecho, con areas anfractuosas de necrosis y cavitación y otro foco consolidado no cavitado en segmento superior del lóbulo inferior derecho, asociado a nódulos centrolobulillares distribuidos al azar de preferencia en el lóbulo inferior derecho. Focos de aumento de la densidad en vidrio esmerilado, de predominio centrolobulillar y en lóbulos inferiores. En la región subcarinal se observa un gran conglomerado de adenopatías de centro necrótico que mide 65 mm x 60 mm en sus diámetros transverso y céfalo-caudal. No se observa derrame pleural ni pericardico. Esqueleto sin alteraciones.

Impresión:
Examen negativo para tromboembolismo pulmonar. Voluminosos focos de condensacion necrotizantes en LM y LID, asociados a adenopatias mediastinicas necroticas, plantea infeccion por tuberculosis en paciente inmunodeprimido como primera posibilidad. El patron difuso en vidrio esmerilado sugiere coinfeccion por p. Jirovecii.